Tomografía computada de tórax

Descripción de hallazgos:
Examen técnicamente adecuado, con buena opacificación de la arteria pulmonar y sus ramas. No se observa defectos de llene en el árbol arterial pulmonar compatibles que sugieran trombos. Tronco de la arteria pulmonar de 32 mm de diámetro. Cámaras cardiacas de tamaño conservado, con relación VD/VI < 1. Aorta de calibre normal, ateromatosis parcialmente calcificada y algunas placas hipodensas de superficie irregular en la aorta descendente. Reemplazo valvular aórtico. No se observa linfonodos mediastínicos aumentados de tamaño. Leve derrame pleural bilateral mayor a izquierda. Pericardio sin alteraciones. Árbol traqueo-bronquial principal permeable, con escasas secreciones en la tráquea y bronquios fuente izquierdo. Leve engrosamiento difuso de las paredes bronquiales. Algunas opacidades cicatriciales pulmonares apicales bilaterales, asociadas a enfisema paraseptal y centrolobulillar de predominio en lóbulos superiores. Opacidad de relleno alveolar peribroncovasculares periféricas en los segmentos basales posteriores de ambos lóbulos inferiores de predominio derecha y en el lóbulo medio. Esqueleto torácico sin lesiones infiltrativas evidentes. Electrodos epipericárdicos. Alambres de esternotomía alineados y continuos.

Impresión diagnóstica:
Examen sin evidencias de tromboembolismo pulmonar. Aumento de calibre del tronco la arteria pulmonar. Cambios postquirúrgicos de reemplazo valvular aórtico. Ateromatosis aórtica. Opacidades de relleno alveolar basales posteriores de ambos lóbulos inferiores y lóbulo medio, que pueden estar en contexto cuadro inflamatorio-infeccioso. Moderado enfisema pulmonar. Leve derrame pleural bilateral mayor izquierda.